Informe de TC de tórax

Hallazgos:
Adecuado contraste de la arteria pulmonar y sus ramas, no se observaron defectos de llenado que sugieran trombos. Tronco de la arteria pulmonar mide 25 mm, de calibre normal. Corazón de tamaño normal, no se observa derrame pericárdico. Aorta torácica permeable y de calibre normal. Reservorio de quimioterapia en región pectoral derecha, con extremo de catéter en vena cava superior. Se ha resuelto el derrame pleural. Linfonodo subaórtico de 9 mm, inespecífico. Vía aérea principal permeable. Leve dilatación bronquial cilíndrica en los lóbulos inferiores. No se observa focos de condensación ni nódulos pulmonares. Banda atelectásica en el segmento basal anteromedial del lóbulo inferior izquierdo. Sin lesiones óseas de aspecto agresivo.

Impresión diagnóstica:
Sin evidencia de tromboembolismo pulmonar ni diseminación torácica.